TC de tórax

Hallazgos:
Aorta torácica de calibre y trayecto conservados en todos sus segmentos. Tronco de la arteria pulmonar de 28 mm de diámetro. Corazón de tamaño normal. Linfonodos mediastínicos de tamaño normal. Superficies pleurales y pericardio sin alteraciones. Árbol traqueo-bronquial principal permeable. Pulmones con algunas pequeñas pequeñas condensaciones parenquimatosas y focos de opacidades en vidrio esmerilado basales izquierdas. Fractura de los arcos posterolaterales de la tercera, cuarta, quinta y sexta costillas derechas con conminución de la cuarta y quinta costilla, que se acompañan de leve a moderado neumotórax derecho, enfisema de las partes blandas de la pared torácica superior ipsilateral y atelectasias parcial del lóbulo pulmonar inferior derecho y subsegmentaria del lóbulo medio. Fractura conminuta del borde inferolateral de la escápula derecha.

Impresión:
Fracturas costales de la tercera a la sexta costilla derecha, con neumotórax secundario de leve-moderada cuantía. Fractura de la escápula derecha. Las opacidades parenquimatosas en vidrio esmerilado y las condensaciones basales izquierdas pueden corresponder a focos de contusión pulmonar.